Hallazgos:
Árbol traqueo-bronquial principal permeable. No se observan imágenes de condensación ni nódulos sospechosos. Quiste de 5 mm del LSD sin cambios. Superficies pleurales y pericardio sin alteraciones. Corazón de tamaño normal, con relación VD/VI < 1. Ateromatosis cálcica de vasos supraaórticos y coronarios sin variación. No se observan linfonodos mediastínicos aumentados de tamaño. Espondilosis dorsal. Esqueleto torácico sin lesiones de aspecto agresivo.

Impresión:
Examen sin signos de diseminación en el tórax.